Tomografía computada de tórax

Hallazgos:
Traquea y bronquios principales derechos permeables. Masa central de 39 x 30 mm que impresiona de origen pulmonar que comprime el bronquio fuente izquierdo asociado a atelectasia completa del lóbulo inferior izquierdo y parcial del superior izquierdo, con desviación del mediastino y corazón ipsilateralmente. Que impronta y compromete el esófago adyacente. Existe un menor realce del parenquima del lóbulo inferior tras la administración de medio de contraste. Moderado derrame pleural izquierdo. Adenopatías paratraqueales derechas superiores e inferiores, para y sub aorticas de hasta 14 mm. Grandes vasos mediastínicos de trayecto y calibre normal. Corazón de tamaño normal.

Impresión:
Masa de probable origen pulmonar central que genera atelectasia completa de lóbulo inferior izquierdo y parcial del lóbulo superior izquierdo. Que impresiona comprometer el esófago adyacente. Moderado derrame pleural izquierdo Adenopatías mediastinicas.